Hallazgos:
Se observa focos de relleno alveolar peribroncovasculares y bandas atelectasicas en ambos lóbulos superiores, con áreas de atenuación en vidrio esmerilado adyacentes. Uno de ellos en el lobulo superior derecho presenta una configuración particular, con la zona mas densa en la periferia y el centro con atenuación en vidrio esmerilado. El árbol tráqueo bronquial principal se observa permeable. Las estructuras vasculares mediastínicas no presentan alteraciones. Linfonodo pre-vascular de 1 cm. de diámetro. Catéter de quimioterapia con su extremo distal en vena cava superior. No se observa linfonodos mediastínicos aumentados de tamaño.

Impresión:
En ausencia de un cuadro clínico de infección y por el aspecto y distribución de las opacidades pulmonares multifocales descritas, cabría plantear la posibilidad de una neumonia organizada ¿toxicidad a drogas?.